Informe de TC de tórax

Hallazgos:
Tráquea y bronquios permeables y de calibre conservado. No se observan focos de condensación ni nódulos. Pequeña opacidad parenquimatosa en el segmento ápico posterior del lóbulo superior izquierdo, de 7 mm., inespecífica que pudiera corresponder a un pequeño foco inflamatorio a este nivel. Superficies pleurales normales. No se observa derrame ni neumotórax. No se visualizan imágenes de enfisema o bulas. Grandes vasos de configuración y calibre conservado. Corazón de tamaño normal. No se observa linfonodos hiliares o mediastínicos aumentados de tamaño.

Impresión:
Examen sin hallazgos significativos.